Tomografía computada de tórax

Hallazgos:
Árbol tráqueo-bronquial principal permeable. Grandes vasos mediastínicos de trayecto y calibre normal. Pulmones bien insuflados, sin imágenes de condensación. Los pequeños nódulos derechos de 4 y 5 mm no presentan cambios, al igual que el pequeño nódulo izquierdo. No han aparecido otros nódulos. No se observa derrame pleural. No se observa linfonodos mediastínicos aumentados de tamaño. Corazón de tamaño normal.

Impresión diagnóstica:
Nódulos pulmonares estables.